Informe de TC de tórax
Hallazgos: Vía aérea principal permeable. No se observa focos de condensación. Atelectasia de los segmentos basales posteriores de los lóbulos inferiores. Engrosamiento septal liso pulmonar bilateral moderado, asociado algunas opacidades parcheadas en vidrio esmerilado perihiliares en los lóbulos superiores. No se identifica nódulos de carácter sospechoso. Leve derrame pleural bilateral. Grandes vasos mediastínicos permeables. Aumento de calibre del tronco de la arteria pulmonar, mide 33 mm. Algunas placas de ateroma parcialmente calcificadas aórticas. Corazón de tamaño normal. Calcificaciones coronarias. No se observa derrame pericárdico. Leve dilatación de arterias bronquiales hasta 2,7 mm, nacen desde arteria subclavia izquierda, arco aórtico y aorta descendente. No se observa adenopatías. Pequeña hernia hiatal por deslizamiento. Catéter central derecho con extremo distal en vena cava superior. Esqueleto torácico sin lesiones destructivas.
Impresión diagnóstica: Hallazgos compatibles con edema pulmonar. Leve derrame pleural bilateral. Atelectasia parcial de los lóbulos inferiores. Dilatación del tronco de la arteria pulmonar y leve dilatación de arterias bronquiales. Ateromatosis aortocoronaria.